Hallazgos: Vía aérea principal permeable. Leve dilatación bronquial en regiones posteriores de ambos lóbulos inferiores. Trazas de enfisema pulmonar. Se identifican algunas opacidades en vidrio esmerilado y tenue retículo subpleural en el segmento anterior del LSD, lóbulo medio y segmento lingular inferior, inespecífico. No se identifican focos de condensación. Opacidad nodular adosada a la cisura de 6 mm y morfología poligonal, pudiera corresponder un linfonodo intrapulmonar. No se identifica derrame pleural ni neumotórax. Corazón de tamaño normal. Calcificaciones en arterias coronarias y mínimas en válvula aórtica. Aorta torácica levemente aumentada de diámetro en segmento ascendente, mide 42 mm. Restantes de los vasos mediastínicos de trayecto y calibre normales. Leve ateromatosis aórtica. Pequeñas adenopatías en ligamento pulmonar paraaórticas derechas de 7 mm. No se observan otros linfonodos mediastínicos aumentados de tamaño. Esqueleto torácico sin lesiones destructivas. Disminución de altura de algunos cuerpos vertebrales dorsales medios.
Impresión: Pequeñas adenopatías en ligamento pulmonar, indeterminadas. Imágenes subpleurales en vidrio esmerilado en zonas anteriores inespecíficas, pudieran ser por hipoinsuflación. Ateromatosis aortocoronaria y leve dilatación de aorta ascendente.